Tomografía computada de tórax
Hallazgos: Extensa ateromatosis con múltiples placas blandas agrupadas que comprometen el cayado aórtico, la aorta descendente intratorácica y abdominal. Presenta úlceras aórticas parcialmente trombosadas de 21 mm en el segmento infundibular, y de 23 mm en el segmento infrarrenal izquierdo. Dichas lesiones no muestran signos de complicación aguda actual. No se identifican segmentos aneurismático ni rasgos de disección. Úlcera del tercio proximal de la arteria mesentérica superior, sin signos de disección, permeable hacia distal. Estenosis crítica del tercio proximal de la arteria renal izquierda por una placa blanda. Determina signos de atrofia renal ipsilateral. Estenosis moderada del tercio proximal de la arteria subclavia derecha, del tercio proximal de la AC izquierda y del tercio proximal del tronco celíaco. Corazón de tamaño aumentado a expensas de cavidades izquierdas. Discreto engrosamiento concéntrico del VI. Calcificaciones del plano mitral. Ateromatosis coronaria de tres vasos. Arteria pulmonar de calibre normal, mide de 28 mm. En la serie parenquimatosa, se observan múltiples focos de condensación multifocales, con aspecto nodular, algunos de ellos con halo en vidrio esmerilado, de predominio periféricos y en el tercio superior y medio. Dichas condensaciones no demuestran signos de cavitacion. Tampoco hay presencia de derrame pleural Bandas atelectásicas del lóbulo medio y de ambos lóbulos inferiores. Tráquea y bronquios principales permeables. Pequeño divertículo traqueal postero lateral derecho, en el tercio proximal. Linfonodos mediastínicos de tamaño normal.
Impresión: Focos de condensación multifocales bilaterales de aspecto inflamatorio - infeccioso. Extensa ateromatosis aórtica, de los vasos supraaórticos y de las principales ramas viscerales. Ateromatosis coronaria de tres vasos. Cardiomegalia a expensas de cavidades izquierdas y signos de hipertrofia concéntrica del VI.